TC de tórax

Hallazgos:
Vía aérea principal permeable. No se observa imágenes de condensación. Fenómenos atelectásicos en lóbulo medio, língula y lóbulos inferiores. No se observan nódulos pulmonares mayores de 3 mm. Pequeño foco fibrótico peribroncovascular en segmento basal posterior del lóbulo inferior izquierdo. No se observa derrame pleural ni neumotórax. Grandes vasos mediastínicos de trayecto conservado. Aumento de calibre de la aorta ascendente de hasta 41 mm. Corazón de tamaño normal. Prótesis valvular aórtica. Linfonodos mediastínicos e hiliares de tamaño normal. Pequeña hernia hiatal por deslizamiento. Imagen quística renal izquierda de aproximadamente 49 mm. Alambres de cerclaje esternales continuos.

Impresión:
Hernia hiatal. Leve dilatación de aorta ascendente.